Hallazgos: Arbol traqueobronquial principal permeable. En ambos lóbulos superiores mayor a derecha se encuentra septos engrosados asociados a nódulos de pequeño tamaño Extenso aumento de volumen y densidad de planos subcutaneo e intermusculares de la pared toracida, dorso y axila izquierdas, asociado a adenopatias axlilares. Aorta y arteria pulmonar de calibre normal. Corazon de tamaño normal, no se ve derrame pericardico. Derrame pleural bilateral moderado. Atelectasia pasiva bibasal. No se ve neumotorax.
Impresión diagnóstica: Extensa lesión infiltrativa de las partes blandas cervical inferior, axilar, periescapular y del dorso a izquierda en el contexto de su enfermedad de base. Los hallazgos descritos en el parénquima pulmonar pueden corresponder a linfangitis carcinomatosa o a edema pulmonar. Derrame pleural bilateral.